Tomografía computada de tórax

Hallazgos:
Árbol traqueo bronquial principal permeable. Opacidades periféricas con disminución de volumen en segmento posterior del lóbulo superior derecho. Finas opacidades centro lobulillares en ambos lóbulos superiores mayor a derecha. No observo imágenes sugerentes de masas pulmonares. Derrame pleural bilateral de leve cuantía. Aorta y arteria pulmonar de trayecto y calibre normal. En el mediastino se observa algunas adenopatías de ubicación en la ventana aorto pulmonar y subcarinales, de hasta 10 mm de diámetro menor. La tiroides presenta un nódulo hipodenso con calcificaciones en su lóbulo derecho. Adenopatía pre vascular anterior a la aorta ascendente de 11 mm de diámetro menor. Corazón globalmente aumentado de tamaño, no observo alteraciones pericárdicas.

Impresión:
Condensación periferica en lóbulo superior derecho. Las pequeñas opacidades centro lobulillares de lóbulos superiores pudieran corresponder a compromiso infeccioso. Adenopatías mediastínicas. Nódulo del lóbulo tiroideo derecho, se sugiere su estudio dirigido con ultrasonido. Derrame pleural bilateral.